TC de tórax

Descripción de hallazgos:
Árbol tráqueo-bronquial principal permeable, con algunas secreciones traqueales. Leve engrosamiento de la pared bronquial. Grandes vasos mediastínicos de trayecto y calibre normal. Placas de ateroma cálcicas en aorta y troncos supraaórticos Marcapaso con electrodos en aurícula derecha y ventrículo derecho. Pulmones sin imágenes de condensación. Nódulo de 3 mm en segmento basal lateral del LID. Opacidad de 10 mm en lóbulo medio rodeando foco de bronquioloectasia. No se observa derrame pleural. No se observan linfonodos mediastínicos aumentados de tamaño. Corazón de tamaño normal. Imagen quística cervico-dorsal superficial posterior izquierda de 21 mm. En imágenes de abdomen superior se observan quistes renales bilaterales y cicatrices renales izquierdas.

Impresión:
Pequeño nódulo pulmonar derecho de naturaleza indeterminada. Ateromatosis aórtica y de troncos supraaórticos. Quiste cutáneo cervical posterior izquierdo. Quistes renales bilaterales. Cicatrices renales izquierdas.